TC de tórax

Hallazgos:
Tráquea y bronquios principales permeables y de calibre conservado. Importante ascenso del hemidiafragma izquierdo, con atelectasia pasiva del lóbulo inferior y de parte del lóbulo superior izquierdo. No se observan nódulos ni masas pulmonares. Condensación de aspecto atelectásico en segmentos posteriores de lóbulo inferior derecho. Desviación del mediastino al lado derecho secundario a la parálisis diafragmática descrita. Grandes vasos de configuración y calibre conservado. Corazón de tamaño normal. No se observan adenopatías hiliares o mediastínicas. Glándulas suprarrenales normales.

Impresión:
Parálisis diafragmática a izquierda con ascenso importante del diafragma y ocupación de parte del hemitórax por estructuras intraabdominales. No se observan signos de rotura diafragmática. Atelectasia pasiva del pulmón izquierdo. Condensación atelectásica basal posterior derecha.